Hallazgos: Vía aérea principal permeable, con algunas secreciones en tráquea, bronquios fuente derecho y para el lóbulo inferior derecho. Engrosamiento bronquial difuso leve. No se observan imágenes de condensación ni nódulos pulmonares mayores de 5 mm. Pequeño nódulo de 4 mm de morfología poligonal, en el segmento posterior del lóbulo superior derecho. Densidades reticulares de distribución subpleural y predominio en lóbulos inferiores, asociando la presencia de vidrio esmerilado y numerosas imágenes cistoídeas aspecto enfisematoso. Moderado enfisema centroacinar y paraseptal de predominio en las regiones medias y superiores. Corazón con prominencia del VI.. Calcificaciones en vasos coronarios, extensas en vasos izquierdos. También se observan calcificaciones en el plano valvular aórtico. En espacio prevascular, adyacente al pericardio a derecha, se observa una lesión de contornos bien definidos y de densidad cercana al agua (9 UH) de 11 x 61 x 56 mm en sus diámetros anteroposterior y transverso y longitudinal respectivamente, de aspecto no agresivo. Grandes vasos mediastínicos de calibre y trayecto conservado. Calcificaciones en arco de la aorta, la aorta descendente y en vasos supraaórticos. Prótesis vascular en aorta infra diafragmática, con pequeña saliente de perfil periprotésica de paredes calcificadas hacia el aspecto postero lateral izquierdo a nivel del origen de arteria renal izquierda. Adenopatía paratraqueal inferior izquierda de 10 mm. Se observan linfonodos subcarinales de hasta 10 mm. Esqueleto torácico sin lesiones de aspecto infiltrativo. Cambios degenerativos en columna dorsal.
Impresión: Moderado enfisema pulmonar. Signos de enfermedad intersticial asociada al tabaco (RB-ILD). Ateromatosis aorto-coronaria y de vasos supraaórticos. Lesión hipodensa mediastínica anterior que corresponde a un quiste o un divertículo pericárdico. Prótesis vascular en aorta subdiafragmática, con saliente de origen periprotésico, que puede corresponder a un aneurisma antiguo.